TC DE TÓRAX

HALLAZGOS:
Árbol traqueo-bronquial principal permeable. Pulmones adecuadamente insuflados. No se observa focos de condensación ni nódulos pulmonares. Superficies pleurales y pericárdica sin alteraciones. Corazón de tamaño conservado. Grandes vasos mediastínicos de trayecto y calibre normal. Ateromatosis coronaria. No se observan linfonodos mediastínicos, hiliares ni axilares aumentados de tamaño. Esqueleto torácico sin lesiones de aspecto agresivo. Leve dilatación esofágica.

IMPRESIÓN:
Tomografía computada de tórax sin evidencia de diseminación de primario conocido. Ateromatosis coronaria.